Informe de TC de tórax
Hallazgos: Árbol tráqueo-bronquial principal permeable. No se observa nódulos pulmonares. No hay evidencias de derrame pleural ni neumotórax. Grandes vasos mediastínicos de configuración y calibre normal. Aorta torácica de calibre normal, permeable, con calcificaciones parietales a nivel del arco. No se identifican linfonodos mediastínicos aumentados de tamaño. Corazón de tamaño normal sin signos de derrame pericárdico.
Impresión: Control de Ca renal. Examen sin evidencias de diseminación secundaria intratorácica.